TC de tórax
Hallazgos: Arbol traqueobronquial principal permeable. Pequeño nódulo calcificado de 2 mm de diámetro en el segmento anterior del lóbulo superior derecho. Pequeño foco de condensación triangular de base pleural en el segmento basal posterior del lóbulo inferior derecho. Nódulo paracisural de 3 mm de diámetro en el segmento superior del lóbulo inferior derecho. Las estructuras vasculares mediastínicas no presentan alteraciones salvo algunas placas calcificadas en las paredes aórticas y ramas supraaórticas. Cámaras cardiacas de tamaño normal. Calcificaciones en arterias coronarias. No se observa derrame pericárdico. Colelitiasis.
Impresión: Pequeño nódulo de naturaleza indeterminada en el segmento superior del lóbulo inferior derecho. Fooo de condensación periferico en el lobulo inferioor derecho cuyo diagnóstico diferencial incluye foco neumónico organizado versus secuelas de infarto pulmonar.